Tomografía computada de tórax

ANTECEDENTES CLÍNICOS: Nódulos omentales. Nódulos pulmonares. Se compara con examen del 22/02/2015.

Impresión:
Árbol traqueobronquial principal permeable. No se observan imágenes de condensación. El nódulo de 3 mm en la cisura mayor visualizado en examen previo ha disminuido de tamaño, actualmente de 2 mm (imagen 72). Nódulo calcificado de 2 mm en el segmento anterior del LSD, benigno, (imagen 46), sin cambios. Patrón de atenuación en mosaico difuso, con disminución del calibre de los vasos en las áreas de menor atenuación. Superficie pleural y pericardio sin alteraciones. Corazón de tamaño normal. Grandes vasos mediastínicos de calibre y trayecto normales. Ateromatosis cálcica aórtica leve. Linfonodos paratraqueales inferiores derechos y subcarinales de hasta 10 mm, sin cambios. Linfonodos hiliares bilaterales de hasta 7 mm. Linfonodo retrocrural de 9 mm, sin cambios. Linfonodos para aórticos, subaórticos, paraesofágicos aumentados en número, de tamaño normal, sin cambios. No se observan lesiones traumáticas ni destructivas en el esqueleto toráxico. IMPRESIÓN TOMOGRÁFICA: Disminución de tamaño del nódulo cisural derecho, el que es de aspecto benigno. No se han agregado nuevos nódulos. Resto sin cambios.